INFORME DE TC DE TÓRAX

HALLAZGOS:
Se logra adecuado contraste a nivel de arteria pulmonar y ramas segmentarias. No se observan defectos de llene sugerentes de trombos. Arteria pulmonar a nivel de la bifurcación mide 30 mm. Cámaras cardiacas de tamaño normal, sin desviación de septo y con relación VD/VI menor a 1. Árbol tráqueo-bronquial principal permeable. Grandes vasos mediastínicos de trayecto y calibre normal. Pulmones bien insuflados, sin imágenes de condensación ni nódulos. No se observa derrame pleural. No se observa linfonodos mediastínicos aumentados de tamaño. Adenopatía hiliar derecha de 10 mm. Imagen de lesion expansiva con densidad de partes blandas, y una gran lesion litica osea del manubrio esternal. Alteración difusa del esqueleto visible caracterizada por numerosas lesiones liticas de distintos tamaños, fracturas costales bilaterales de arcos posteriores bajos.

IMPRESIÓN:
Examen negativo para tromboembolismo pulmonar. Adenopatía hiliar. Lesión expansiva del manubrio esternal y alteración ósea difusa en el contexto de mieloma.